Informe de TC de tórax

Descripción de hallazgos:
Vía aérea principal permeable. No se observa focos de condensación. Los nódulos pulmonares que se controlan permanecen estables en número y tamaño, la mayoría subsólidos, el mayor en el segmento medial del lóbulo medio de 7 mm. No se observa derrame pleural ni pericárdico, tampoco adenopatías. Pequeña hernia diafragmática posterior derecha con contenido adiposo. Grandes vasos mediastínicos de calibre normal. Arteria subclavia derecha aberrante, como variante anatómica. Corazón de tamaño normal. Sin lesiones óseas de carácter agresivo. Pequeñas imágenes hipodensas en los cuerpos vertebrales, sin variaciones. Calcificaciones puntiformes en los senos renales.

Impresión:
Estabilidad de los nódulos pulmonares que se controlan.